TC de tórax

Hallazgos:
Examen técnicamente adecuado, con buena opacificación de la arteria pulmonar y sus ramas. No se observa defectos de llene en el árbol arterial pulmonar compatibles con trombos. Tronco de la arteria pulmonar de 23 mm de diámetro. Cámaras cardiacas de tamaño conservado, con relación VD/VI < 1. Pericardio fino. Ateromatosis del arco aórtico, troncos supraaorticos y de las arterias coronarias. No se observan linfonodos mediastínicos aumentados de tamaño. No se observa derrame pleural. Pequeña hernia hiatal por deslizamiento. Árbol traqueo-bronquial principal permeable. Bandas atelectasicas hacia los segmento basales posteriores del LII, segmento medial del LM y lingular inferior. No se observan opacidades en vidrio esmerilado, focos de condensación ni nódulos de aspecto sospechoso. Esqueleto torácico sin lesiones traumaticas ni destructivas.

Impresión diagnóstica:
Examen sin evidencias de tromboembolismo pulmonar. Ateromatosis aortocoronaria.